Informe de TC de tórax

Hallazgos:
Árbol tráqueo-bronquial principal permeable. Pulmones bien insuflados, sin imágenes de condensación ni nódulos sospechosos. No se observa derrame pleural. No se observa linfonodos mediastínicos aumentados de tamaño. Grandes vasos mediastínicos de trayecto y calibre normal. Corazón de tamaño normal. Incidentalmente se observan defectos de llene sugerentes de trombos en ramas subsegementarias basal posterior derecha y basal anteromedial izquierda. Arteria pulmonar a nivel de la bifurcación de calibre normal. Hígado con múltiples lesiones hipovasculares compatibles con implantes secundarios.

Impresión:
Signos de tromboembolismo pulmonar de ramas subsegmentarias basal posterior derecha y basal anteromedial izquierda, sin signos de sobrecarga del ventrículo izquierdo. Múltiples lesiones focales hepáticas compatibles con implantes secundarios.